INFORME DE TC DE TÓRAX
HALLAZGOS: Árbol traqueo-bronquial principal permeable, con leve engrosamiento parietal bronquial difuso. Pulmones adecuadamente insuflados, sin imágenes de condensación ni nódulos sospechosos. Nódulos sólidos poligonales de 5 mm pericisural izquierdo (imagen 137) y de 3 mm basal posterior derecho (imagen 251), sugerentes de linfonodos intrapulmonares. pequeños nódulos calcificados izquierdos aislados, benignos. No se observa derrame pleural ni neumotórax. Corazón de tamaño normal, sin derrame pericárdico. Grandes vasos mediastínicos de trayecto y calibre normales. Defectos de llenado centrales y algunos periféricos parcialmente oclusivos en ramas arteriales para los lóbulo medio e inferior derechos, con algunas extensiones segmentarias y subsegmentarias. También se observan defectos de llenado segmentarios basal posterior y lateral del lóbulo inferior izquierdo. No se observan linfonodos mediastínicos, hiliares ni axilares aumentados de tamaño. Nódulo tiroideo izquierdo hipodenso de 18 mm. En las porciones visibles del abdomen se observa parcialmente el riñón izquierdo aumentado de tamaño a expensas de una masa hipovascular que también ocupa el seno renal y presenta trombo tumoral que compromete la vena renal con extensión hacia la cava inferior. Lesiones focales hepáticas (2) redondeadas hipodensas de hasta 17 mm. Esqueleto torácico sin lesiones de aspecto agresivo.
IMPRESIÓN: Tromboembolismo pulmonar lobar derecho y segmentario izquierdo, de aspecto agudo y sin signos de sobrecarga derecha. Sin evidencia de diseminación torácica. Nódulo tiroideo izquierdo. Masa renal izquierda de aspecto neoplásico con trombo tumoral que compromete la vena renal y cava inferior. Lesiones focales hepáticas de aspecto secundario.